Hallazgos:
Árbol traqueo-bronquial principal permeable. Engrosamiento bronquial. Enfermedad pulmonar difusa caracterizada por densidades reticulares intralobulillares y bronquiectasias por tracción, de distribución central y periférica, sin gradiente creaneo caudal. No se observa panalización. Nódulos en vidrio esmerilado de 5 y 7 mm en el segmento apical del LSD (imágenes 38 y 35). Nodulo en vidrio esmerilado en el segmento superior del LID (imagen 82). Superficies pleurales y pericardio sin alteraciones. Corazón de tamaño normal. Ateromatosis aórtica. Grandes vasos mediastínicos de trayecto y calibre normales. No se observan linfonodos mediastínicos aumentados de tamaño. Esqueleto torácico sin lesiones traumáticas ni infiltrativas evidentes.

Impresión:
Enfermedad pulmonar difusa fibrosante con patrón inconsistente con UIP. Nódulos pulmonares derechos subsólidos de naturaleza indeterminada. Se sugiere controlar. Ateromatosis aórtica.